Tomografía computada de tórax
Hallazgos: Vía aérea principal permeable. No se observa foco de condensación. Disminución de tamaño de la opacidad en el segmento apicoposterior del lóbulo superior izquierdo, actualmente mide 2 x 2 mm de diámetro. Persiste el engrosamiento septal y liso de predominio en ambos lóbulos inferiores. Han disminuidos de tamaño y en número los nódulos centrolobulillares y áreas de vidrio esmerilado asociado a estos últimos. Los nódulos pulmonares del lóbulo medio (imagen 198) del lóbulo superior derecho, en su segmento apical (imágenes 92) y apical del lóbulo superior izquierdo no presentan variaciones significativas, respecto a estudio previo. Algunas imágenes de enfisema centrolobulillar en el lóbulo superior derecho y língula. Corazón de tamaño normal. Opacidad subpleural en región posterior basal izquierda, que posiblemente corresponde a una atelectasia. Leve enfisema. Grandes vasos mediastínicos de calibre y trayecto normales. Ateromatosis cálcica del arco aórtico y aorta descendente. Calcificaciones en arterias coronarias. Linfonodos mediastínicos e hiliares sin cambios. En imágenes de abdomen superior se observa cálculos en la vesícula biliar e hidronefrosis izquierda.
Impresión: Disminución de tamaño y regresión de algunas de las opacidades nodulares y áreas de vidrio esmerilado. Pequeños nódulos pulmonares inespecífico sin cambios. Leve disminución del compromiso intersticial pulmonar bilateral. Adenopatías hiliares y mediastínicas sin variaciones. Colelitiasis. Ateromatosis aórtica y de arterias coronarias.